TOMOGRAFÍA COMPUTADA DE TÓRAX
HALLAZGOS: Examen técnicamente adecuado, con buena opacificación de la arteria pulmonar y sus ramas. No se observan defectos de llene categóricos en el árbol arterial pulmonar compatibles con trombos. No se representa adecuadamente la rama de la arteria pulmonar para el LSI. Tronco de la arteria pulmonar mide 31 mm de diámetro. Cámaras cardiacas de tamaño conservado, con relación VD/VI < 1. Restantes grandes vasos mediastínicos de calibre normal. No se observan linfonodos mediastínicos aumentados de tamaño. Adenopatías hiliares bilaterales de hasta 13 mm a derecha. Leve derrame pericárdico. Sin derrame pleural. Árbol traqueo-bronquial principal permeable. Leve engrosamiento bronquial difuso. Bronquiectasias cilíndricas del LSI. Disminución de volumen del pulmón izquierdo a expensas del lóbulo superior, con atelectasias, opacidades lineales y bandas parenquimatosas de aspecto secuelar. Moderado enfisema paraseptal y centrolobulillar bilateral de predominio en el LSD. Nódulos centrolobulillares, y opacidades lineales y parcheadas en vidrio esmerilado bilaterales de predominio en el LSD y LM. Nódulos pulmonares bilaterales calcificados de hasta 6 mm en el LSD (imagen 121). Finas atelectasias subsegmentarias bilaterales. No se aprecian focos de condensación parenquimatosa. Esqueleto torácico sin lesiones infiltrativas evidentes. Lesiones focales hepáticas de 5 cm en el segmento VI y de 1,6 cm en el segmento III. Colecistolitiasis. Divertículo del fondo gástrico. Nódulo peritoneal de 7 mm adyacente al bazo.
IMPRESIÓN: Examen sin evidencias de tromboembolismo pulmonar. Moderado enfisema pulmonar de predominio en el LSD. Nódulos centrolobulillares y opacidades en vidrio esmerilado bilaterales de predominio a derecha que pueden estar en contexto inflamatorio - Infeccioso. Leve dilatación del tronco de la arteria pulmonar, lo cual puede estar en contexto de hipertensión pulmonar. Severa disminución de volumen del LSI, con bronquiectasias y atelectasias de aspecto secuelar. Adenopatías hiliares bilaterales de predominio a derecha. Nódulos pulmonares bilaterales calcificados presuntamente benignos. Leve derrame pericárdico. Lesiones focales hepáticas que se sugiere estudiar dirigidamente. Colecistolitiasis. Pequeño nódulo peritoneal adyacente al bazo, de naturaleza indeterminada.